Tomografía computada de tórax
Descripción de hallazgos: Examen técnicamente adecuado, con buena opacificación de la arteria pulmonar y sus ramas. No se observan defectos de llene en el árbol arterial pulmonar compatibles con trombos. Tronco de la arteria pulmonar de 20 mm de diámetro. Cámaras cardiacas de tamaño conservado, con relación VD/VI < 1. Aorta torácica y arteria pulmonar de calibre conservado. No se observa dilatación de arterias bronquiales. Linfonodos mediastínicos e hiliares levemente aumentados de tamaño. Superficies pleurales y pericardio sin alteraciones. Árbol traqueo-bronquial principal permeable. A nivel pulmonar destaca patrón en mosaico más evidente en ambos lóbulos inferiores y lóbulo medio, donde además se observan múltiples bronquiectasias cilíndricas de predominio en la regiones inferiores. Además se identifican nódulos centrolobulillares y algunos en árbol en brote en el lóbulo medio lo que sugiere bronquiolitis infecciosa asociada. Esqueleto torácico sin lesio . nes.
Impresión: Bronquiectasias bilaterales y signos de leve compromiso inflamatorio de la vía aérea distal Hallazgos de bronquiolitis constrictiva.